TC de tórax
Hallazgos: Arteria pulmonar de calibre normal a nivel de su tronco principal, sin defectos de llene sugerentes de trombos. Arbol traqueo bronquial principal se observa permeable. Enfisema en ambos pulmones con predominio hacia los lóbulos superiores. Se observa cambios post actinicos en el lóbulo superior derecho y segmento superior del lobulo inferior derecho, sin cambios significativos. Adenopatía paratraqueal derecha de aproximadamente 2 cm de diámetro, sin cambios. Aorta toracica de calibre normal, con algunas pequeñas placas ateromatosas cálcicas. Corazón de tamaño normal, con discreto engrosamiento y derrame pericárdico. Catéter de quimioterapia con su extremo distal en vena cava superior. Resto del examen sin cambios significativos.
Impresión: Examen negativo para tromboembolismo pulmonar. Secuelas de neumonitis actínica del lóbulo superior derecho y segmento superior del lóbulo inferior derecho. Resto del examen sin variaciones significativas respecto de estudio previo.